Hallazgos:
Árbol tráqueo-bronquial principal permeable. Grandes vasos mediastínicos de trayecto y calibre normal. Pulmones de volumen conservado. No se observa focos de condensación ni evidencias que sugieran compromiso intersticial. No se observa derrame pleural. No se observa linfonodos mediastínicos aumentados de tamaño. Corazón de tamaño normal. No se observa dilatacion esofágica.

Impresión diagnóstica:
Examen sin hallazgos patológicos.